Hallazgos: Artefacto de movimiento respiratorio y adquisición en espiración. Buena opacificación de la arteria pulmonar y sus ramas. No se observa defectos de llene en el árbol arterial pulmonar compatibles con trombos. Vasos mediastínicos de calibre y trayecto conservados. El tronco de la arteria pulmonar de 20 mm de diámetro. Ateromatosis parcialmente calcificada de aorta y vasos supraaórticos. Cámaras cardiacas de tamaño conservado, con relación VD/VI < 1. Calcificaciones coronarias. No se observa linfonodos mediastínicos mayores de 10 mm. Superficies pleurales y pericardio sin alteraciones. Glándula tiroides aumentada de tamaño, con nódulos bilaterales. Árbol traqueo-bronquial principal permeable. No se identifica imágenes de condensación ni nódulos. Vidrio esmerilado parcheado bilateral de predominio basal. Columna dorsal con cambios degenerativos. Acuñamiento de la 12° vértebra dorsal, con leve pérdida del alineamiento del muro posterior vertebral. Secuelas de fracturas costales anteriores bilaterales Catéter venoso central yugular derecho, con extremo distal en vena cava superior. Sonda de alimentación enteral infradiafragmática. Leve neumoperitoneo.
Impresión: Examen sin evidencias de tromboembolismo pulmonar. Enfermedad pulmonar difusa no fibrosante. Fractura por compresión de la 12° vértebra dorsal. Bocio nodular. Ateromatosis aortocoronaria. Leve neumoperitoneo.